Tomografía computada de tórax

Antecedentes: Requerimiento mayor de O2, dímero D en aumento. Se compara con tomografía de hace 1 día. Hallazgos Se logra buena opacificación de la arteria pulmonar y de ramas principales, no identificando defectos de llene categóricos sugerentes de tromboembolismo pulmonar. Tronco de la arteria pulmonar de calibre normal, mide 27 mm. Corazón de tamaño límite normal, con adecuada relación de las cámaras ventriculares. Pericardio sin alteraciones. Aorta torácica de calibre conservado, con placas mixtas en el arco. Vía aérea central principal permeable. Han aumentado significativamente en densidad y algo menos en extensión las opacidades pulmonares bilaterales, observando en este control predominio de las imágenes de condensación y persistencia del vidrio esmerilado. Nódulo sólido de 4 mm en lóbulo superior derecho (imagen 131), otro nódulo poligonal de 6mm en LM (imagen 95) y un quiste aéreo aislado en la periferia del lóbulo superior izquierdo de 7 mm, sin cambios. No se agregado derrame pleural. Esqueleto torácico sin lesiones agresivas evidentes. Leve aumento difuso del tamaño de la glándula tiroides.

Impresión:
Estudio sin evidencia de tromboembolismo pulmonar. Control de neumonía Covid 19 conocida, con progresión en densidad y extensión de las opacidades pulmonares bilaterales. Bocio. Resto sin cambios.